Hallazgos:
Tráquea y bronquios permeables. Significativa resolución del compromiso de relleno alveolar pulmonar bilateral, solo persistiendo tenues áreas de vidrio esmerilado en ambos lóbulos superiores de predominio peribroncovascular y un pequeño foco de condensación perihiliar izquierdo. En língula inferior, donde antes se observaba un foco de condensación con un área central de necrosis, en control actual se identifica un pequeño foco de condensación residual asociado a pequeña imagen cavitada comunicada al bronquio segmentario. No se han agregado nuevos focos de condensación ni nódulos pulmonares. Ya no se observa derrame pleural. Pericardio sin alteraciones. Corazón de tamaño normal. En este estudio no contrastado se observa mayor densidad de la pared del miocardio respecto al lumen vascular aórtico, como signos tomográficos de anemia. No se han agregado adenopatías mediastínicas ni axilares. Catéter venoso yugular derecho en vena cava superior. Resto del estudio sin nuevos hallazgos relevantes que consignar.

Impresión diagnóstica:
Significativa disminución del compromiso parenquimatoso pulmonar bilateral, persistiendo dos pequeños focos de condensación hiliares izquierdos residuales y algunas áreas de atenuación en vidrio esmerilado predominantemente en lóbulos superiores. Resolución del foco de condensación con centro necrótico de la língula. Resto sin cambios.